TC de tórax
Descripción de hallazgos: Árbol tráqueo-bronquial principal permeable. Grandes vasos mediastínicos de trayecto y calibre normal. Nódulo pulmonar calcificado de 14 mm de diámetro en el segmento apicoposterior del lobulo superior izquierdo, con pequeños nódulos satélites calcificados, de aproximadamente 5 mm de diámetro. No se observa derrame pleural. No se observa linfonodos mediastínicos aumentados de tamaño. Corazón de tamaño normal. Pequeña calcificación en la arteria coronaria izquierda.
Impresión diagnóstica: Nódulos calcificados de aspecto residual en el lobulo superior izquierda.